TC de tórax

Hallazgos:
Árbol traqueo-bronquial principal permeable. No se observan imágenes de condensación. Nódulo pulmonar sólido de 4 mm en la língula (imagen 163). Atelectasias lineales en base izquierda. Superficies pleurales y pericardio sin alteraciones. Corazón de tamaño normal. Marcapasos bicameral de la región pectoral izquierda, con electrodos continuas y con extremos en aurícula y VD. Grandes vasos mediastínicos de trayecto y calibre normales. Ateromatosis aorta descendente leve. No se observan linfonodos mediastínicos aumentados de tamaño. Esqueleto torácico sin lesiones traumáticas ni infiltrativas evidentes.

Impresión:
Examen sin hallazgos significativos.